TC de tórax

Hallazgos:
Árbol traqueobronquial principal permeable. Pequeño quiste aéreo paratraqueal posterolateral derecho, que puede corresponder a un divertículo, sin signos de complicación. Pulmones adecuadamente insuflados. No se observan imágenes de condensación ni nódulos sospechosos. Superficies pleurales y pericardio sin alteraciones. Corazón de tamaño normal. Grandes vasos mediastínicos de calibre y trayecto conservados. Linfonodos mediastínicos, axilares e hiliares de tamaño normal. Esqueleto torácico sin lesiones agresivas evidentes.

Impresión diagnóstica:
Examen sin hallazgos patológicos.